Informe de TC de tórax

Descripción de hallazgos:
Árbol tráqueo-bronquial principal permeable. Grandes vasos mediastínicos de trayecto y calibre normal. Opacidades multifocales bilaterales en vidrio esmerilado. No se observa engrosamiento del intersticio axial ni peribroncovascular asociado. Derrame pleural bilateral moderado. No se observa linfonodos mediastínicos aumentados de tamaño. Corazón de tamaño normal.

Impresión:
Multiples focos de atenuacion en vidrio esmerilado que podrian estar en el contexto de un cuadro infeccioso inicial.